TC DE TÓRAX

DESCRIPCIÓN DE HALLAZGOS:
Aorta torácica de calibre y trayecto conservados en todos sus segmentos. Algunas placas calcificadas parietales del cayado y aorta descendente, arteria coronaria descendente anterior, origen de troncos supraaorticos y segmento proximal del tronco braquiocefalico derecho. En la porción tubular de la aorta ascendente no se observan calcificaciones Tronco de la arteria pulmonar de 27 mm de diámetro. No se observan defectos de llene endovasculares evidentes en el árbol arterial pulmonar compatibles con trombos Corazón de tamaño normal. Hipertrofia concéntrica del VI. Válvula aortica tricúspide con gruesas calcificaciones en sus velos. Linfonodos mediastínicos de tamaño normal. No se observa derrame pleural. Árbol traqueo-bronquial principal permeable. Pulmones adecuadamente insuflados, sin imágenes de condensación. Dos nódulos de hasta 4 mm en el LID. Nódulos de contornos poligonales, el mayor de 10 mm en la cisura menor, compatible con linfonodos. Nódulo calcificado de 4 mm en el segmento superior del LID, benigno. No se observa derrame pleural. Hernia hiatal por deslizamiento de aproximadamente 37 mm. Esqueleto torácico sin lesiones óseas destructivas. Cambios degenerativos multisegmentarios de la columna dorsal. Nódulo tiroideo izquierdo hipodenso de 9 mm.

IMPRESIÓN DIAGNÓSTICA:
Ateromatosis calcificada aortocoronaria. Valvulopatía aórtica. Hipertrofia concéntrica del VI. Hernia hiatal por deslizamiento. Pequeño nódulo tiroideo izquierdo.